Informe de TC de tórax

Antecedentes:
Sepsis foco pulmonar.

Hallazgos:
Vía aérea principal permeable, se visualizan algunas secreciones en la tráquea. Múltiples condensaciones de predominio peribroncovasculares en los segmentos apicoposterior del lóbulo superior izquierdo, apical antero-medial y posterior del lóbulo inferior izquierdo. Opacidades nodulares en segmento lingular inferior y segmento anterior del lóbulo superior derecho. Áreas en vidrio esmerilado en el segmento basales del lóbulo inferior derecho y en segmentos língulares. Leve enfisema paraseptal derecho. No se observa derrame pleural. Pericardio fino. Corazón de tamaño normal. Grandes vasos mediastínicos de trayecto y calibre normal. Tronco de la arteria pulmonar de 26 mm de diámetro. Linfonodo paratraqueal izquierdo aumentado de tamaño de hasta 14 mm de diámetro. Esqueleto óseo torácico sin lesiones óseas traumáticas ni destructivas.

Impresión diagnóstica:
Múltiples focos de condensaciones del pulmón izquierdo. Opacidades nodulares pulmonares bilaterales de posible causa inflamatoria-infecciosa, se sugiere controlar. Adenopatía paratraqueal izquierda. Leve enfisema para septal derecho.